Tomografía computada de tórax

Hallazgos:
Tráquea y árbol bronquial principal permeable. Engrosamiento parietal concéntrico de los bronquios fuente, con extensión al segmento proximal de los bronquios lobares, mayor a izquierda, alcanzando un grosor parietal de 8 mm, lo que determina leve disminución de calibre de la columna aérea, esto se asocia a leve aumento de densidad del tejido adiposo circundante. En el lóbulo medio el engrosamiento parietal se extiende a los bronquios segmentarios, asociándose a una atelectasia en banda del segmento lateral. Nódulo sólido de 4 mm en segmento superior del lóbulo inferior izquierdo (imagen 164). No se observa focos de condensación. Engrosamientos pleuro-parenquimatosos en los lóbulos superiores, a derecha se extienden hasta el lóbulo medio, determinando una opacidad nodular de aspecto atelectásico en el segmento posterior del lóbulo superior de aproximadamente 18 mm. No se observa derrame pleural ni neumotórax. Corazón de tamaño normal. No se observa derrame pericárdico. Grandes vasos mediastínicos de trayecto conservado. El tronco de la arteria pulmonar mide 30 mm. Ateromatosis calcificada del arco aórtico y de arterias coronarias. Linfonodos mediastínicos de tamaño conservado. Algunos a nivel paratraqueal inferior derecho, subcarinales e hiliares presentan pequeñas calcificaciones. Foco de enostosis en el cuerpo vertebral de T12. No se observan lesiones óseas de aspecto agresivo. Leve aumento difuso de tamaño de la glándula tiroides. Leve engrosamiento parietal concéntrico del esófago proximal, sin alteración del tejido adiposo circundante.

Impresión:
Engrosamiento parietal bronquial bilateral según lo descrito, de aspecto inflamatorio. Dados los antecedentes, los hallazgos son compatibles con granulomatosis con poliangeítis (Wegener). Engrosamientos pleuro-parenquimatosos de lóbulos superiores y lóbulo medio, que pueden corresponder a fibroelastosis pleuropulmonar. Nódulo sólido en el lóbulo inferior izquierdo, de naturaleza indeterminada. Ateromatosis aórtica y coronaria. Bocio difuso. Leve engrosamiento parietal del esófago proximal, inespecífico.